Tomografía computada de tórax
Hallazgos: Árbol traqueo bronquial principal permeable. Opacidad nodular mal delimitada supradiafragmática en segmento basal posterior del lóbulo inferior izquierdo de 8 mm de diámetro aproximado. Banda parenquimatosa retráctil en el lóbulo superior derecho, que podría corresponder a secuela quirúrgica Enfisema pulmonar leve, caracterizado por presencia de pequeñas bulas bilaterales. No observo derrame pleural. En el mediastino se ve adenopatías múltiples, una de 15 mm por delante del tronco venoso izquierdo, paratraqueal inferior derecha de 14 mm y varios linfonodos subcarinales no confluentes, con diámetros cortos de aproximadamente 5-8 mm. La aorta y arteria pulmonar de calibre normal. Corazón de tamaño normal. Marcapaso definitivo en pared torácica superior izquierda, la punta del electrodo se encuentra a nivel del ventrículo derecho. Fracturas costales consolidadas izquierdas.
Impresión: Secuela parenquimatosa del lóbulo superior derecho post quirúrgica. Adenopatías mediastínicas. Pequeña opacidad nodular del lóbulo inferior izquierdo.